Informe de TC de tórax
Descripción de hallazgos: Vía aérea principal permeable. No se observa focos de condensación ni nódulos pulmonares sospechosos. No han aparecido signos de enfermedad pulmonar intersticial. Superficies pleurales y pericardio sin alteraciones Grandes vasos mediastínicos de calibre normal. Troncos supraaórticos de origen convencional. Como variante la arteria vertebral izquierda nace del arco aórtico. No se identifica adenopatías mediastínicas. Persisten linfonodos axilares bilaterales aumentados de tamaño , que miden hasta 14 mm en su eje axial menor y no han variado significativamente. Esqueleto torácico sin lesiones infiltrativas. Leve engrosamiento del plano dermo-epidérmico de la región axilar izquierda, inespecífico.
Impresión: Estudio sin elementos de enfermedad pulmonar intersticial difusa. Adenopatías axilares bilaterales, sin variación significativa.